Descripción de hallazgos: Examen técnicamente adecuado, con buena opacificación de la arteria pulmonar y sus ramas. Defecto de llene excéntrico que ocupa parcialmente el lumen de la rama para el segmento posteromedial del lóbulo inferior izquierdo en su origen. Hacia distal esta rama segmentaria se encuentra permeable, y el parénquima pulmonar sin signos de infarto. No se observan defectos de llene en el árbol arterial pulmonar compatibles con trombos. Tronco de la arteria pulmonar de 23 mm de diámetro. Cámaras cardiacas de tamaño conservado, con relación VD/VI < 1. Grandes vasos mediastínicos sin alteraciones. Como variante anatómica, la arteria vertebral izquierda se origina directamente de la aorta. No se observan linfonodos mediastínicos aumentados de tamaño. Derrame pleural bilateral, moderado a derecha y leve a izquierda. Sin derrame pericárdico. Árbol traqueo-bronquial principal permeable. Tenues opacidades parenquimatosas parcheadas en vidrio esmerilado en el pulmón izquierdo. Atelectasias de gran parte del lóbulo inferior derecho, y presencia de atelectasias subsegmentarias bilaterales. Sin imágenes de condensación ni nódulos mayores de 5 mm. Esqueleto torácico sin lesiones traumáticas ni infiltrativas evidentes. Ascitis moderada.
Impresión: Examen sin evidencias de tromboembolismo pulmonar agudo. Trombo parietal excéntrico en el origen de la rama de la arteria pulmonar para el segmento posteromedial del lóbulo inferior izquierdo, de aspecto subagudo-crónico. Derrame pleural bilateral, mayor a derecha, con atelectasia de gran parte del lóbulo inferior derecho y presencia de otras atelectasias subsegmentarias bilaterales. Tenues opacidades parenquimatosas en vidrio esmerilado del pulmón izquierdo, inespecíficas. Ascitis moderada.